Descripción de hallazgos: Tráquea y bronquios principales permeables, de calibre normal. En ambos campos pulmonares se observan numerosos nódulos sólidos (14 en total), el de mayor tamaño en el segmento basal lateral derecho, de 8 mm. No se observan focos de condensación, ni compromiso del intersticio pulmonar. Grandes vasos mediastínicos permeables, de calibre y trayecto normales. La arteria pulmonar mide 23 mm. No se observan adenopatías mediastínicas, hiliares ni parietales. Corazón de tamaño normal. No hay evidencia de derrame pericárdico. No se observa derrame pleural ni neumotórax. Engrosamiento pleural izquierdo con imágenes hiperdensas subpulmonares de naturaleza indeterminada. Estructura ósea sin hallazgos de relevancia que consignar. Signos de mastectomía izquierda.
Impresión: Nódulos pulmonares bilaterales compatibles con metástasis.